TC DE TÓRAX

HALLAZGOS:
Estudio limitado por artefacto de hipoventilación y movimiento. Tráquea y bronquios principales permeables. Imagen endoluminal en tráquea distal, que puede corresponder a secreción o lesión nodular. No identifico imágenes categóricas de condensación ni nódulos mayores de 6 mm. Tenue retículo periférico subpleural en campo pulmonar derecho. Estructuras del mediastino desplazadas levemente a derecha. Severo derrame pleural izquierdo, con atelectasia completa del lóbulo inferior y parcial del lóbulo superior ipsilateral. El parénquima colapsado presenta adecuado realce, sin áreas de hipodensidad. No se identifican engrosamientos pleurales nodulares evidentes. Mínimo derrame pleural derecho, con atelectasias hacia el aspecto posterior del campo pulmonar. Engrosamiento septal liso y tenue opacidad en vidrio esmerilado adyacente al derrame. Corazón de tamaño normal. Calcificaciones en vasos coronarios. Grandes vasos mediastínicos de calibre normal. Elongación de la aorta y de troncos supraaórticos, con placas ateromatosas parcialmente calcificadas. Pericardio fino, sin derrame. No se identifican adenopatías mediastínicas. Esqueleto torácico sin lesiones agresivas evidentes. Cambios degenerativos de la columna. En segmentos visibles del abdomen se observa la vesícula biliar escleroatrófica con su pared calcificada y fistulizada a una asa que impresiona corresponder al un duodeno.

IMPRESIÓN:
Severo derrame pleural izquierdo, con atelectasia lobar inferior y parcial del lóbulo superior. Leve derrame pleural derecho. Imagen endoluminal traqueal, que puede corresponder a contenido o lesión polipoidea, se sugiere controlar. Ateromatosis aortocoronaria y de vasos supraaórticos. Vesícula escleroatrófica fistulizada a duodeno.